Tomografía computada de tórax

Hallazgos:
Árbol tráqueo-bronquial principal permeable. Corazón aumentado de tamaño a expensas de cavidades derechas. Aorta y ramas supraaórticas principales de calibre normal y permeables. Tronco de la arteria pulmonar de calibre dentro de rangos normales. Adenopatía retrocrural derecha de 23 mm de diámetro menor, con centro hipodenso. Leve derrame pleural basal derecho, asociado a atelectasia pasiva de los segmentos dependientes. No observo otros focos de condensación. En los cortes altos del abdomen se identifica un hígado heterogéneo, con contornos nodulares, bazo aumentado de tamaño y abundante circulación colateral, con presencia de várices esófago-gástricas. Leve cantidad de líquido libre abdominal.

Impresión:
Leve derrame pleural derecho, con atelectasia pasiva de segmentos dependientes. Cardiomegalia a expensas de cavidades derechas. Adenopatía retrocrural derecha. Signos de daño hepático crónico, asociado a hipertensión portal, caracterizada por esplenomegalia, circulación colateral y leve ascitis.